Tomografía computada de tórax
Descripción de hallazgos: Tráquea y bronquios principales permeables. Estructuras mediastínicas de trayecto y calibre normales. El linfonodo adyacente la vena cava superior no ha variado de tamaño. Corazón de tamaño normal. No se identifican nódulos pulmonares sospechosos. No se observa derrame pleural.
Impresión: Ca de ovario en control, sin evidencia de diseminación intratorácica.